TC de tórax
Hallazgos: Vía aérea principal permeable. Engrosamiento difuso de las paredes bronquiales. No se observa focos de condensación. Algunas opacidades lineales, en vidrio esmerilado y de relleno alveolar en la periferia de los segmentos basales del lóbulo inferior izquierdo y, en menor medida, del lóbulo inferior derecho, peribronquiolares. No se identifica nódulos pulmonares mayores de 4 mm. No se observa derrame pleural. Grandes vasos mediastínicos permeables y de calibre conservado. Placas de ateroma parcialmente calcificadas aórticas y en troncos supraaórticos. Corazón de tamaño normal. No se observa derrame pericárdico. No se identifica adenopatías mediastínicas. Sonda enteral avanzada a abdomen. Esqueleto torácico sin lesiones destructivas.
Impresión: Sin evidencias de diseminación secundaria. Los hallazgos descritos en los lóbulos inferiores, especialmente a izquierda, pueden ser de origen inflamatorio o aspirativo. Ateromatosis aórtica.